Tomografía computada de tórax
Hallazgos: Vía aérea principal permeable, con algunas secreciones traqueales. Leve enfisema paraseptal y centroacinar. Resolución del foco de condensación y del vidrio esmerilado circundante de segmentos basales posterior y lateral del lóbulo inferior izquierdo, evidenciándose una fina banda atelectásica subsegmentaria con algunas dilataciones bronquiales residuales. También se evidencia disminución de tamaño y densidad de los nódulos bilaterales de distribución centrolobulillar del lóbulo medio y lóbulo inferior izquierdo. Pequeños nódulos en ambos lóbulos superiores menores a 4 mm, indeterminados. No se observa derrame pleural ni pericárdico. Grandes vasos mediastínicos de calibre normal. Mínima ateromatosis aórtica. Corazón de tamaño normal. No se observan linfonodos mediastínicos aumentados de tamaño. Adenopatía redondeada axilar izquierda de 10 mm. No se identifican lesiones óseas de aspecto agresivo. Cambios degenerativos de la columna dorsolumbar. Signos de daño hepático crónico. Lesión focal hipodensa en el segmento IVa de 13 mm. Colaterales portosistémicas y várices perigástricas. Esplenomegalia. Adenopatías del hilio hepático y mesentéricas, todos hallazgos sin cambios.
Impresión diagnóstica: Resolución del foco neumónico del lóbulo inferior izquierdo persistiendo banda atelectásica subsegmentaria, y resolución casi completa de las opacidades nodulares centrolobulillares bilaterales. Leve enfisema pulmonar. Ateromatosis aórtica. Pequeña adenopatía axilar izquierda, inespecífica. Resto sin cambios significativos que consignar.